INFORME DE TC DE TÓRAX
HALLAZGOS: Examen técnicamente limitado por hipoinsuflaciòn pulmonar y artefactos por movimientos respiratorios. En estas condiciones: Árbol traqueo-bronquial principal permeable. Áreas mal delimitadas de vidrio esmerilado, más prominente porciones declives de las bases pulmonares, que se puede deber a hipoinsuflación. Parece menos probable un proceso inflamatorio - Infeccioso. No se identifican imágenes de condensación ni nódulos sospechosos. No se observa derrame pleural ni pericárdico. Superficies pleurales y pericardio sin alteraciones. Corazón aumentado de tamaño, a expensas principalmente de cámaras izquierdas. Grandes vasos mediastínicos de trayecto y calibre normales. No se observan linfonodos mediastínicos aumentados de tamaño. Esqueleto torácico sin lesiones traumáticas ni destructivas evidentes. Dispositivo de marcapasos con electrodos con extremo distal en aurícula y ventrículo derechos.
IMPRESIÓN: Vidrio esmerilado de predominio en bases pulmonares, puede corresponder a hipoinsuflación. No se puede descartar un proceso inflamatorio - Infeccioso. Cardiomegalia.